TC DE TÓRAX
HALLAZGOS: Vía aérea principal permeable. No se observa focos de condensación ni nódulos pulmonares de carácter sospechoso. Bandas atelectásicas bibasales. No se observa derrame pleural. Grandes vasos mediastínicos de calibre normal. Calcificaciones en la válvula aórtica. Algunas placas de ateroma calcificadas en la raíz aórtica y en la primera porción de la aorta ascendente tubular, otras calcificaciones en el arco y la aorta descendente. Corazón de tamaño conservado. Calcificación del anillo mitral y calcificaciones en arterias coronarias. Nódulo densamente calcificado en el tejido adiposo epipericárdico izquierda de 12 mm. Marcapasos en hemitórax anterior izquierdo, con extremo de electrodos en orejuela derecha y tercio apical del VD. No se observa lesiones óseas de carácter infiltrativo. Hernia hiatal por deslizamiento, con fondo gástrico ascendido al tórax. Nódulo exofítico hipodenso renal derecho de aspecto quístico.
IMPRESIÓN: Ateromatosis aortocoronaria. Hernia hiatal.